Tomografía computada de tórax
Hallazgos: Vía aérea principal permeable. Leve engrosamiento septal liso en el lóbulo superior izquierdo, posiblemente por edema. Derrame pleural bilateral moderado, con densidad de agua y sin signos de organización, mayor que en examen previo. Atelectasia parcial de los lóbulos inferiores, de mayor tamaño a izquierda. No se observa nódulos pulmonares sospechosos. Grandes vasos mediastínicos de calibre conservado. Extensas calcificaciones parietales aórticas y en troncos supraaórticos. Corazón de tamaño normal. Calcificaciones coronarias y signos de revascularización miocárdica. Leve derrame pericárdico, de leve menor cuantía. Persiste colección mediastínica retroesternal hiperdensa en delimitada, con algunas áreas hipodensas en su espesor, sin alteraciones significativas del tejido circundante, impronta el pericardio anterior, de menor tamaño que en examen previo, mide 5,3 x 2,8 x 8,5 cm (previo 7.5 x 3.5 x 10 cm). No se observa neumomediastino, neumotórax ni otras colecciones líquidas en el mediastino. Esqueleto torácico sin lesiones destructivas o infiltrativas. Alambres de esternotomía continuos y bien alineados, no hay signos de dehiscencia ni osteólisis esternal. Catéter epicutáneo izquierdo con extremo distal en vena cava superior. No se observa adenopatías mediastínicas. Vesícula biliar no distendida, con numerosos cálculos pequeños en el lumen. Quiste renal izquierdo sin cambios y pequeño nódulo cortical renal izquierdo con densidad de tejido adiposo, compatible con angiomiolipoma.
Impresión: Colección hemática mediastínica retroesternal, de menor tamaño que en examen previo. Moderado derrame pleural bilateral, mayor que en examen previo. Resto sin variaciones significativas.